Antecedentes:
Tabaquismo crónico.

Hallazgos:
Tráquea y bronquios permeables. Engrosamiento bronquial bilateral. Bandas atelectásicas subsegmentarias basales bilaterales. No se observan focos de condensación ni nódulos mayores de 5 mm. Pequeñas opacidades nodulares centrolobulillares superiores. Superficies pleurales normales. Aorta torácica y arteria pulmonar de calibre conservado. Placas de calcio en la pared aórtica. Corazón de tamaño normal. Linfonodos hiliares y mediastínicos sin alteraciones. Pequeña hernia hiatal. Estructura ósea sin lesiones.

Impresión diagnóstica:
Signos inflamatorios bronquiales y de bronquiolitis respiratoria.